Tomografía computada de tórax
Hallazgos: La traquea se observa desviada moderadamente a derecha debido a una masa tiroidea izquierda que mide 5,8 x 6,5 cm., de aspecto heterogéneo. El lúmen traqueal se visualiza permeable. Bronquios pulmonares permeables. Hipoinsuflación pulmonar. No se observan focos de condensación. En ambos pulmones se visualizan áreas que simulan atrapamiento aéreo que podría estar dado sólo por la hipoinsuflación pulmonar. Corazón de tamaño normal. Ateromatosis aórtica. No se observan linfonodos hiliares o mediastínicos aumentados de tamaño. Superficies pleurales normales. No se observan lesiones óseas.
Impresión diagnóstica: Masa tiroidea izquierda. No se observan hallazgos sugerentes de diseminación secundaria intratorácica de su patología de base. Ateromatosis aórtica.